Tomografía computada de tórax

Hallazgos:
Tráquea y bronquios permeables y de calibre normal. En el pulmón derecho se observan tenues opacidades en vidrio esmerilado de distribucion peribronquial y centrolobulillar que pueden corresponder a residuos inflamatorios de su cuadro infeccioso. No se observan focos de consolidación pulmonar. Superficies pleurales normales. La aorta ascendente mide 30 mm y la descendente 22 mm. La arteria pulmonar principal mide 24 mm. Corazón de tamaño normal. Linfonodos mediastínicos sin alteración.

Impresión diagnóstica:
Signos inflamatorios de la vía aérea distal en el pulmón derecho.